HALLAZGOS: Árbol tráqueo-bronquial principal permeable. Discreta dilatación de la arteria pulmonar. No se observa defectos de llene sugerentes de trombo en ramas principales, No es posible descartar su presencia en ramas perifericas (examen no solicitado con técnica de angio TC pulmonar). Pulmones bien insuflados, sin sombras de condensación ni nódulos. No se observa derrame pleural. No se observa linfonodos mediastínicos aumentados de tamaño. Corazón de tamaño normal.
IMPRESIÓN: Leve dilatacion del tronco de la arteria pulmonar